Tomografía computada de tórax

Hallazgos:
Árbol tráqueo-bronquial principal permeable. Bandas atelectásicas bibasales, mayores a izquierda. Nódulo de 2mm en el segmento basal anterior del lobulo inferior izquierdo. Nódulo de 2 mm paracisural en el segmento anterior del lóbulo superior derecho. Grandes vasos mediastínicos de configuración y calibre normal. No se observa derrame pleural ni neumotórax. Linfonodos mediastínicos de tamaño dentro de límites normales. Corazón de tamaño normal. Pequeña hernia diafragmática posterior derecha que contiene solo tejido adiposo. Pequeño imagen cálcica de 3mm en el lóbulo tiroideo izquierdo.

Impresión:
Pequeños nódulos pulmonares de naturaleza indeterminada. Si se estima pertinente controlar, se sugiere realizarlo en un plazo no inferior a un año.